Hallazgos:
Examen técnicamente adecuado, con buena opacificación de la arteria pulmonar y sus ramas. No se observan defectos de llene en el árbol arterial pulmonar compatibles con trombos. Tronco de la arteria pulmonar de 28 mm de diámetro. Cámaras cardiacas de tamaño conservado, con relación VD/VI < 1. Pericardio sin alteraciones Placas ateromatosas de la aorta torácica y abdominal, algunas de ellas calcificadas. No se observan linfonodos mediastínicos aumentados de tamaño. No se observa derrame pleural ni neumotórax Árbol traqueo-bronquial principal permeable. Pulmones moderadamente insuflados, sin imágenes de condensación ni nódulos sospechosos. Atelectasias subsegmentarias bibasales. Cambios degenerativos multisegmentarios esqueleto torácico.

Impresión diagnóstica:
Examen sin evidencias de tromboembolismo pulmonar. Ateromatosis cálcica de la aorta.